Tomografía computada de tórax

Descripción de hallazgos:
Examen técnicamente limitado por presencia de importante artefacto de movimiento que degrada la calidad de la imagen. Árbol traqueo-bronquial principal permeable. Pequeños focos de relleno alveolar en ambos lóbulos inferiores, en el segmento lateral del lóbulo medio y en el segmento apical del lóbulo superior izquierdo asociadas a áreas de vidrio esmerilado de predominio basal, sin presencia de panalización. Leve derrame pleural bilateral. Pericardio sin alteraciones. Corazón aumentado de tamaño. Grandes vasos mediastínicos de trayecto normales. Arteria pulmonar aumentada de calibre, mide 34 mm de diámetro. Adenopatías mediastínicas paratraqueales superiores e inferiores, subcarinales, paraaórticos e hiliares bilaterales de hasta 15 mm. Esqueleto torácico sin lesiones.

Impresión:
Focos de relleno alveolar y vidrio esmerilado que pudiesen ser de origen infeccioso. Leve derrame pleural bilateral. Adenopatías mediastínicas. Cardiomegalia. Aumento del calibre de la arteria pulmonar.